Descripción de hallazgos: Árbol traqueo-bronquial principal permeable. Ha disminuido significativamente la opacidad en vidrio esmerilado que se observaba previamente. Persiste el retículo retículo intralobulillar subpleural, asociado a bronquiectasias por tracción de predominio basal izquierdo. No se observa panal. No han aparecido imágenes de condensación ni nódulos mayores de 4 mm. Superficies pleurales y pericardio sin alteraciones. Corazón y grandes vasos sin variaciones. No se observan linfonodos mediastínicos mayores de 10 mm. Fracturas costales antiguas consolidadas en el séptimo, octavo, noveno y décimo arco costal derecho. Marcado aumento de la cifosis dorsal. Hernia hiatal sin cambios.
Impresión: Enfermedad pulmonar intersticial con regresión significativa del compromiso de aspecto inflamatorio (vidrio esmerilado) al comparar con estudio previo.